TC de tórax

Hallazgos:
Árbol traqueo-bronquial principal permeable. Pulmones adecuadamente insuflados, sin imágenes de condensación. Algunas atelectasias subsegmentarias en lóbulo medio y língula. Lesión pulmonar de aspecto quístico, con contenido líquido, en el lóbulo medio, de 81 x 49 x 53 mm en sus diámetros principales, de contornos lobulados y bordes bien definidos, que contacta y desplaza las cisuras mayor y menor. Leve enfisema centrolobulillar de distribución homogenea. Tres nódulos en vidrio esmerilado de hasta 5 mm (imágenes 93, 103 y 108) en el segmento basal lateral del lóbulo inferior izquierdo y de 4 mm (imagen 129) en el segmento basal lateral del lóbulo inferior derecho. Pericardio sin alteraciones. Corazón de tamaño normal. Grandes vasos mediastínicos de trayecto y calibre normales. Algunas placas de ateroma calcificadas aórticas. No se observan linfonodos mediastínicos aumentados de tamaño. Esófago toracico difusamente dilatado. Esqueleto torácico sin lesiones destructivas.

Impresión:
Quiste pulmonar derecho sugerente de quiste hidatídico. Nódulos pulmonares de naturaleza indeterminada. Signos de trastorno motor esofágico. Leve enfisema.